Informe de TC de tórax

Hallazgos:
Árbol tráqueo-bronquial principal permeable. Grandes vasos mediastínicos de trayecto y calibre normal. Pulmones bien insuflados, sin imágenes de condensación. Nódulo de 3 mm en el segmento lateral del lóbulo medio. Nódulo de 3 mm en el segmento apicoposterior del LSI. Nódulo de 5 mm en el segmento superior del LII en relación a un bronquio a este nivel No se observa derrame pleural. No se observa linfonodos mediastínicos aumentados de tamaño. Corazón de tamaño normal.

Impresión:
Nódulos pulmonares de naturaleza indeterminada. Se sugiere control en 6 meses sin uso de contraste